Tomografía computada de tórax
Hallazgos: Tráquea y bronquios de calibre normal, permeables. Nódulo sólido de 6 mm en el segmento anterior del lóbulo superior derecho, sin cambios significativos. No se observa nódulos de carácter sospechoso. Bandas atelectásicas en lóbulos inferiores y língula y banda pleuroparenquimatosa en segmento medial del lóbulo medio, sin variación. Leve enfisema paraseptal. No se observa áreas de condensación. Superficies pleurales lisas. Corazón de tamaño normal. Calcificaciones valvulares aórtica y en arterias coronarias. Arteria pulmonar de calibre normal. Aorta de calibre normal, con múltiples placas de ateroma calcificadas en las paredes, al igual que en origen de troncos vasculares supraaórticos, con disminución de calibre mayor del 50% del segmento proximal de la arteria subclavia izquierda y de la aorta descendente a la altura de la emergencia de las arterias renales No se identifica adenopatías mediastínicas. Pequeño nódulo hipodenso tiroideo derecho. No se identifica lesiones óseas destructivas. Cambios degenerativos dorsolumbares. Lesión quística cortical renal derecha sin variación.
Impresión diagnóstica: Nódulo pulmonar del lóbulo superior derecho, estable por más de 5 años. Leve enfisema pulmonar. Importante ateromatosis aorto-coronaria.